Tomografía computada de tórax
Hallazgos: Tráquea y bronquios principales permeables. Persisten tapones mucosos en bronquios subsegmentarios bilaterales con predominio bibasal algunos de ellos asociados a engrosamiento y dilatación bronquial. Parénquima: Opacidades peribronquiales con atenuación en vidrio esmerilado, foco de condensación en la base del hemitórax izquierdo y el segmento basal posterior derecho. Nódulos pulmonar de 9 mm subpleural derecho, de leve mayor tamaño en estudio anterior (medía 8 mm). Ha aparecido un nódulo basal derecho de 6 mm (imagen 282) Imagen nodular apical derecha sin cambios de tamaño. Leve enfisema pulmonar. Bula apical derecha. Pleura: Normal. Catéter venoso en vena cava superior. Aorta torácica con placas de ateroma en el cayado y aorta descendente. Dilatación sacular en el cayado de 35 mm de diámetro de pared a pared. Arteria pulmonar de calibre conservado. Corazón normal. Linfonodos hiliares y mediastínicos sin cambios. Esófago de grosor normal. Anastomosis esofagoyeyunal sin variaciones. Estructura ósea sin lesiones. Pared torácica sin hallazgos.
Impresión: Tapones mucosos de la vía aérea, con signos inflamatorios peribronquiales y focos de condensación en los lóbulos inferiores. Aparición de un nódulo pulmonar en lóbulo inferior derecho, posiblemente inflamatorio. Aumento leve de tamaño de nódulo pulmonar subpleural en el lóbulo inferior derecho. Resto del estudio sin variaciones.